Tomografía computada de tórax

Hallazgos:
Árbol tráqueo-bronquial principal permeable, con algunas secreciones en su lumen. Pulmones bien insuflados, sin imágenes de condensación ni nódulos mayores de 3 mm. No se observa derrame pleural ni neumotórax. Se observan múltiples adenopatías subaórticas, hiliares izquierdas prevasculares y de la cadena mamaria interna especialmente a derecha las cuales tienden a formar un conglomerado a este nivel y se extienden a mediastino anterior e infiltran el tejido adiposo extrapleural, el manubrio y cuerpo esternal, inserción distal del musculo esternocleidmastoideo izquierdo así como también las primeras uniones costocondrales y la quinta unión costocondral derecha. Se observan también adenopatías axilares bilaterales, la mayor de 48 mm a derecha y 33 mm a izquierda y cervicales bilaterales, la mayor yugular baja a izquierda de 34 mm. Adenopatia infraclavicular bilateral. Grandes vasos mediastínicos de trayecto y calibre normal. Corazón de tamaño normal.

Impresión:
Multiples adenopatias mediastínicas, axilares y cervicales que forman un conglomerado con infiltración de la pared toracica anterior, de aspecto neoplasico. Como primera posibilidad considerar un trastorno linfoproliferativo.